TC de tórax
Descripción de hallazgos: Vía aérea principal permeable. No se observa focos de condensación ni nódulos pulmonares de carácter sospechoso. Trazas de enfisema pulmonar centrolobulillar. Pequeño nódulo calcificado en el lóbulo superior derecho, benigno. Engrosamiento de las paredes bronquiales y de los septos interlobulillares leve, liso, mayor en las bases. Bandas atelectásicas bibasales. Grandes vasos mediastínicos permeables y de calibre normal. Corazón de tamaño conservado. No se observa derrame pericárdico. Calcificaciones en arterias coronarias. También hay algunas placas de ateroma parcialmente calcificadas aórticas y en el origen de los troncos supraaórticos. Cambios quirúrgicos en el esófago distal. No se observa neumotórax ni derrame pleural. Tampoco adenopatías. Algunos linfonodos mediastínicos calcificados. Sin lesiones óseas de carácter agresivo. Nódulo hipodenso tiroideo izquierdo de 5 mm.
Impresión: Algunos signos de edema pulmonar. Ateromatosis aortocoronaria.